TOMOGRAFÍA COMPUTADA DE TÓRAX
DESCRIPCIÓN DE HALLAZGOS: Árbol traqueo-bronquial principal permeable. Extenso proceso expansivo de bordes parcialmente definidos, con densidad de partes blandas, determinando compromiso osteolítico de bordes escleróticos de la región esternal izquierda en relación al manubrio, primera articulación costoesternal y primer arco costal, que desplaza los planos musculares adyacentes, aparentemente sin invadirlos. Se identifica una pequeña área de lítica de bordes escleróticos en el margen medial de la clavícula izquierda. Compresión extrínseca parcial de la vena innominada, la que se encuentra permeable. No se observan imágenes de condensación. No se observan nódulos mayores a 4 mm. Corazón de tamaño normal. Leve cantidad de líquido pericardico. Grandes vasos mediastínicos de trayecto y calibre normales. No se observan linfonodos mediastínicos aumentos de tamaño ni supraclaviculares Vesícula biliar con algunos cálculos en el lumen. Disminución de tamaño del riñón izquierdo, con focos de adelgazamiento del parénquima, de aspecto cicatricial. Tenue nefrograma estriado en el riñón derecho, inespecífico.
IMPRESIÓN: Extenso proceso expansivo de aspecto neoplasico esternocostal izquierdo según lo descrito. Colelitiasis.